DESCRIPCIÓN DE HALLAZGOS:
Tráquea y bronquios principales permeables, de calibre normal. Múltiples focos de condensación de ubicación periférica y de predominio en lóbulos inferiores, también se identifican algunos focos en vidrio esmerilado periféricos en segmentos superiores Sin derrame pleural ni neumotórax. No se observa linfonodos mediastínicos mayores de 10 mm. Corazón de tamaño normal. Sin derrame pericárdico. Tronco de la arteria pulmonar de 29 mm. Restantes grandes vasos mediastínicos de trayecto y calibre normal. Esqueleto torácico sin lesiones infiltrativas ni traumáticas evidentes.

IMPRESIÓN:
Hallazgos descritos son altamente sugerentes de neumonía por covid. Dilatación del tronco de la arteria pulmonar.